Informe de TC de tórax
Antecedentes clínicos: Obs. Derrame pleuropericardico paraneoplasico.
Hallazgos: Examen limitado por hipoinsuflación y artefacto de movimiento. Tráquea y bronquios principales permeables. No se identifican imágenes categóricas de condensación ni nódulos sospechosos. Leve derrame pleural derecho y moderado derrame izquierdo, ambos de densidad líquida. Se asocian atelectasias subsegmentarias basales derechas, parcial de la língula y lobar inferior izquierda. Severo derrame pericárdico, con un espesor máximo de 37 mm. Tronco de la arteria pulmonar de 30 mm. Aorta torácica de calibre conservado. Placas parietales calcificadas aórticas y en vasos supraaórticos. Corazón de tamaño conservado. Calcificaciones en el plano del anillo mitral y en vasos coronarios. No se identifican adenopatías mediastínicas. Esqueleto torácico sin lesiones infiltrativas evidentes. Diminución difusa de la densidad ósea, cambios degenerativos en columna con fractura y aplastamiento del séptimo cuerpo vertebral dorsal. Calcificaciones en parénquima mamario,
Impresión: Severo derrame pericárdico. Moderado derrame pleural izquierdo y leve derecho, con atelectasia lobar inferior izquierda y parcial de la língula. Calcificaciones del anillo mitral. Ateromatosis aortocoronaria y de vasos supraaórticos.